TC DE TÓRAX
HALLAZGOS: Adenopatías mediastínicas confluentes para traqueales bilaterales, aorto pulmonares y subcarinales. Adenopatías hiliares bilaterales. Las adenopatias subcarinales e hiliares derechas comprimen el bronquio intermedio, disminuyendo su calibre a 5 mm aproximadamente. Aumento de grosor del intersticio axial y periférico en el lóbulo superior medio e inferior derecho. Masa pulmonar perifereica en el segmento lateral del lóbulo medio de aproximadamente 4,5 cm de diámetro en el eje mayor. Derrame pleural laminar a derecha. Numerosas lesiones líticas costales y en cuerpos vertebrales. Ambas glandulas SSRR se observan aumentadas de tamaño por numerosas lesiones nodulares. Cámaras cardiacas de tamaño normal. No se observa derrame pericárdico.
IMPRESIÓN: Imagen compatible con Ca pulmonar primario metastático (linfangitis carcinomatosa, adenopatias mediastinicas, lesiones osteolíticas, nodulos SSRR).